Descripción de hallazgos: Árbol tráqueo bronquial principal permeable. Grandes vasos mediastínicos de trayecto y calibre normal, con calcificaciones parietales aórticas. Pulmones adecuadamente insuflados sin imágenes de condensación. Pequeño nódulo de 2 mm en el segmento anterior del lóbulo superior derecho. Nódulo de 2 mm en el segmento medial del lóbulo medio. Leve enfisema paraseptal y centro lobulillar. No se observan linfonodos mediastínicos aumentados de tamaño. Linfonodo retrocrural derecho de 11 mm. Linfonodo de 8 mm para cardiaco derecho. No se observa derrame pleural ni neumotórax. Pequeñas hernias póstero laterales con contenido graso. Corazón de tamaño normal. No se observa derrame pericárdico.
Impresión: Nódulos pulmonares de características indeterminadas ubicadas en el segmento anterior del lóbulo superior derecho, y segmento medial del lóbulo medio. Linfonodos paracardiacos y retrocrurales aumentados de tamaño. Leve enfisema paraseptal y centrolobulillar.